Tomografía computada de tórax
Descripción de hallazgos: Árbol tráqueo-bronquial principal permeable. Grandes vasos mediastínicos de trayecto y calibre normal. Pequeñas placas parietales calcificadas en arco aórtico. Imagen de trombo en torno a cateter venoso del tronco braquiocefalico izquierdo, no oclusivo. Pulmones bien insuflados, sin imágenes de condensación. No se observan nódulos pulmonares mayores a 3 mm. No se observa derrame pleural. No se observa linfonodos mediastínicos aumentados de tamaño. Corazón de tamaño normal. En el tercio inferior del esófago se observa material quirúrgico de esófago-yeyuno anastomosis
Impresión diagnóstica: Trombo en torno a CVC izquierdo. Examen sin signos de diseminación intratorácica de su patología de base.